Hallazgos: Árbol traqueo-bronquial principal permeable. Leve enfisema paraseptal en los ápices de ambos lóbulos superiores, más acentuado derecha.. Engrosamienot de las paredes de los bronquios de predominio perihiliar Pulmones adecuadamente insuflados, sin imágenes de condensación. Quiste aéreo de 13 mm en el lóbulo medio. Nódulo pulmonar en vidrio esmerilado de 5 mm en el lóbulo medio (imagen 268) y un granuloma calcificado en este mismo lóbulo. No se identifican otros nódulos sospechosos mayores a 3 mm. Atelectasias subsegmentarias de la língula. Superficies pleurales y pericardio sin alteraciones. Corazón de tamaño normal. Ateromatosis coronaria. Grandes vasos mediastínicos de trayecto y calibre normales. Placas parietales calcificadas del arco aórtico, tronco arterial braquiocefálico y de la arteria subclavia izquierda. No se observan linfonodos mediastínicos mayores a 10 mm. Leve espondilosis dorsal. Esqueleto torácico sin lesiones traumáticas ni de aspecto agresivo.
Impresión diagnóstica: Examen sin hallazgos sugerentes de neumonía por COVID. Leve enfisema paraseptal bilateral. Pequeño nódulo del lóbulo medio, de naturaleza indeterminada. Ateromatosis aortocoronaria y de los vasos supraaórticos.